Tomografía computada de tórax

Hallazgos:
Traquea y bronquios principales permeables. Se mantiene la condensación atelectásica completa de lóbulo inferior izquierdo y parcial de la língula, de mayor extensión en este último lóbulo. Condensación en el segmento basal posterior del lóbulo inferior derecho, de similar tamaño. No se demostró lesiones pulmonares cavitadas. Persiste el moderado derrame pleural izquierdo, que presenta componente loculado basal medial paramediastinico y derrame libre hacia dorsal y craneal, no observo variación significativa de su cuantía respecto a estudio previo. Corazón de tamaño normal. Pericardio sin alteraciones. Grandes vasos mediastínicos de trayecto y calibre normales. Via venosa subclavia izquierda, con extremo en posición anomala en vena subclavia derecha. Adenopatias subcarinales de hasta 15 mm.

Impresión:
Moderado derrame pleural izquierdo, con componente encapsulado basal medial. Condensación atelectásica completa de lóbulo inferior izquierdo y parcial de la língula y segmento basal posterior del lóbulo inferior derecho. CVC en posición anómala.